Hallazgos:
Árbol traqueo-bronquial principal permeable. Persisten de similar tamaño el nódulo en vidrio esmerilado peribronquiolar en el segmento ápico-posterior del LSI (Imagen 86) y el nódulo sólido de 8 mm en el segmento basal lateral del LII (Imagen 268). No han aparecido otros nódulos. No se observan imágenes de condensación pulmonar. Superficies pleural y pericárdica sin alteraciones. Aorta torácica y arteria pulmonar de calibre conservado. Corazón de tamaño normal. No se observa linfonodos mediastínicos o hiliares aumentados de tamaño. Estructura ósea sin lesiones.

Impresión diagnóstica:
Nódulos pulmonares bilaterales sin cambios con respecto a estudio previo.